Tomografía computada de tórax
Descripción de hallazgos: Árbol traqueo-bronquial principal permeable. Pulmones adecuadamente insuflados, sin imágenes de condensación ni nódulos. Banda atelectásica del LM. Pequeño quiste de 10 mm del segmento anterior del LID. Superficies pleurales y pericardio sin alteraciones. Corazón de tamaño normal. Reemplazo valvular aórtico. Placas calcificadas de arterias coronarias. Bypass de la arteria mamaria interna izquierda (LIMA) a la arteria descendente anterior (ADA), con algunas placas cálcicas. La pared libre del VD se encuentra a 4 mm de el esternón y el tracto de salida contacta con la superficie esternal, lateralizado a izquierda. Grandes vasos mediastínicos de trayecto y calibre normales. Ateromatosis aórtica y de vasos supraaórticos, principalmente en el cayado aórtico. Algunas calcificaciones aspecto anterior y lateral derecho de la aorta ascendente. No se observan linfonodos mediastínicos aumentados de tamaño. Esqueleto torácico sin lesiones traumáticas ni infiltrativas evidentes. Alambres de sutura esternales continuos. Electrodos epipericárdicos en posición paracardiaca derecha.
Impresión: Cambios postquirúrgicos de reemplazo valvular aórtico y bypass de la LIMA a la ADA. Ateromatosis aórtica, vasos coronarios y de arteria mamaria interna izquierda.